Tomografía computada de tórax

Hallazgos:
Árbol traqueobronquial principal permeable. Pulmones adecuadamente insuflados, sin imágenes de condensación ni nódulos. Finas atelectasias bibasales. Superficies pleurales y pericardio sin alteraciones. Corazón de tamaño normal. Grandes vasos mediastínicos de trayecto y calibre normales. La arteria pulmonar mide 20 mm de diámetro. No se observan linfonodos mediastínicos aumentados de tamaño. Esqueleto torácico sin lesiones. Costilla cervical izquierda articulada al primer arco costal. Catéter central derecho con extremo distal en vena cava superior.

Impresión diagnóstica:
Sin hallazgos de significado patológico.